Informe de TC de tórax

Antecedentes:
Esclerosis sistémica, sospecha de NSIP. No se cuenta con exámenes previos.

Descripción de hallazgos:
Vía aérea principal permeable. Opacidad nodular focal sólida peribronquiolar en el segmento anterior del lóbulo superior izquierdo (imagen 98) de aproximadamente 13 mm, determina leve retracción del parénquima adyacente. Imagen en banda en la língula, adyacente a la cisura mayor, posiblemente residual. Pequeñas densidades centrolobulillares en vidrio esmerilado en el segmento basal posterior del lóbulo inferior derecho y tenue vidrio esmerilado en el segmento basal lateral del mismo lóbulo. Nódulo en vidrio esmerilado de 7 mm en el segmento basal lateral del lóbulo inferior izquierdo (imagen 230). No se observa o derrame pleural. Engrosamientos pleuropulmonares apicales bilaterales, inespecíficos. No se observa signos de enfermedad inicial. Grandes vasos mediastínicos de calibre normal. Calcificaciones parietales aórticas y en troncos supraaórticos. Corazón de tamaño normal. Calcificación del anillo mitral. No se observa derrame pericárdico. Tampoco se identifica adenopatías. Esqueleto torácico sin lesiones traumáticas o destructivas.

Impresión diagnóstica:
Opacidad nodular focal del lóbulo superior izquierdo y focos de vidrio esmerilado de lóbulos inferiores, de naturaleza indeterminada, pudieran ser de origen inflamatorio. Se sugiere controlar al menos en 6-8 semanas. Signos de bronquiolitis del lóbulo inferior derecho. Ateromatosis aórtica.